Hallazgos:
Árbol traqueo-bronquial principal permeable. Pulmones sin imágenes de condensación ni nódulos mayores de 5 mm. Opacidades reticulares en segmentos posteriores que revierten al adquirir en prono. Atelectasias subsegmentarias en lóbulos inferiores. Superficies pleurales y pericardio sin alteraciones. Corazón de tamaño normal. Grandes vasos mediastínicos de calibre normal. Aorta torácica elongada. No se observa linfonodos mediastínicos aumentados de tamaño. Menor densidad ósea del esqueleto torácico, sin lesiones infiltrativas evidentes. Fracturas por aplastamiento de los cuerpos vertebrales T9, T11 y L1. Secuelas de fracturas costales derechas.

Impresión:
Atelectasias subsegmentarias bibasales. Fracturas por aplastamiento de los cuerpos vertebrales T9, T11 y L1.